Descripción de hallazgos:
Vía aérea principal permeable, con engrosamiento parietal bronquial difuso, secreciones traqueales y en bronquios segmentarios del lóbulo inferior derecho. Leve dilatación bronquial cilíndrica bibasal. Algunos focos parcheados de atenuación en vidrio esmerilado peribroncovasculares en el segmento posterior del lóbulo superior derecho, segmentos superiores de los lóbulos inferiores y segmentos basales del lóbulo inferior derecho. Atelectasia en banda en el lóbulo superior izquierdo, con nódulos calcificados, el de mayor tamaño de aproximadamente 14 mm, retrae el parénquima adyacente. Otras atelectasias subsegmentarias de aspecto secuelar se identifican en el segmento apical del lóbulo superior derecho y en el segmento apicoposterior a izquierda. Moderado enfisema pulmonar de predominio centroacinar. No se observa nódulos de morfología sospechosa. Placas pleurales calcificadas a izquierda, una de ellas en la superficie diafragmática. Corazón de tamaño normal. Pericardio sin alteraciones. Grandes vasos mediastínicos de calibre y trayecto normales. Mínima ateromatosis aórtica. No se identifica adenopatías mediastínicas. Esqueleto torácico sin evidencia de lesiones traumáticas ni destructivas. Pequeño nódulo hipodenso tiroideo derecho.

Impresión:
Focos parcheados en vidrio esmerilado bilaterales, con tapones mucosos, de probable etiología inflamatoria, considerar aspiración. Moderado enfisema pulmonar. Placas pleurales calcificadas izquierdas y cambios de aspecto cicatricial en lóbulos superiores. Ateromatosis aórtica. Pequeño nódulo tiroideo derecho.